Tomografía computada de tórax

Descripción de hallazgos:
Tráquea y bronquios principales permeables. Grandes vasos mediastínicos de calibre normal. No se observa linfonodos mediastínicos aumentados de volumen. Signos de fibrosis pulmonar, de distribución asimétrica, con mayor compromiso del pulmón izquierdo, el cual presenta importante disminución de volumen. Algunas áreas de fibrosis se observan de mayor confluencia en relación a control previo. Los nódulos del lóbulo medio y del segmento superior del lóbulo inferior derecho, no presentan variaciones; miden aproximadamente 3 y 5 mm de diámetro respectivamente. Corazón discretamente aumentado de tamaño.

Impresión:
Control CA gástrico. Pequeños nódulos pulmonares de naturaleza indeterminada, sin cambios. Fibrosis pulmonar.